Tomografía computada de tórax
Hallazgos: Tráquea y bronquios principales permeables. Los nódulos sólidos del segmento posterior del lóbulo superior derecho (imagen 101), y del segmento lateral del lóbulo medio (imagen 155) , sin cambios. El nódulo cavitado de 3 mm del segmento apicoposterior del lóbulo superior izquierdo (imagen 100) y el nódulo sólido de 5 mm , en el segmento basal posterior del lóbulo inferior izquierdo (imagen 209), no presentan cambios. Cambios post quirurgicos de resección del nodulo del LII. Grandes vasos mediastínicos de trayecto y calibre conservados. El tronco de la arteria pulmonar mide 22 mm. Corazón de tamaño normal. Superficies pleurales y pericardio sin alteraciones. No se identifican linfonodos mediastínicos mayores de 10 mm. Esqueleto óseo torácico sin lesiones de aspecto decido. Reservorio de quimioterapia en la región pectoral derecha, con extremo distal en vena cava superior.
Impresión: Estabilidad de los nódulos pulmonares conocidos. Cambios postquirurgicos de resección de nodulo en LII